Descripción de hallazgos: Vía aérea traqueo-bronquial principal permeable. Cambios cicatriciales de lobectomía inferior derecha. No se observan nódulos pulmonares. Superficies pleurales y pericárdicas sin alteraciones. Corazón de tamaño normal. Grandes vasos mediastínicos de trayecto y calibres normales. El tronco de la arteria pulmonar mide 25mm y la aorta ascendente mide 29 mm. No se observan linfonodos mediastínicos de mayores a 10 mm. de diámetro. Esqueleto torácico sin cambios degenerativos.
Impresión: Cambios postquirúrgicos en lóbulo inferior derecho. No se observan signos de recidiva o diseminación de su enfermedad en el tórax.